Hallazgos:
Adecuado contraste de arteria pulmonar y ramas principales. No se observa defectos de llene sugerentes de trombos. El tronco de la arteria pulmonar mide 21 mm. Corazón de tamaño normal, con una relación VD/ VI menor de uno. Aorta torácica permeable y de calibre conservado, con algunas placas de ateroma parietales parcialmente calcificadas. No se observa linfonodos mediastínicos aumentados de tamaño. Vía aérea principal permeable. Fenómenos atelectásicos en lóbulo medio, língula y lóbulos inferiores. No se observa focos de condensación. No se observa derrame pleural ni neumotórax.

Impresión diagnóstica:
Examen sin evidencias de tromboembolismo pulmonar.